Informe de TC de tórax

Descripción de hallazgos:
Examen técnicamente adecuado, con buena opacificación de la arteria pulmonar y sus ramas. Se identifican defectos de llene compatibles con trombos agudos segmentarios y subsegmentarios bilaterales, comprometiendo en los segmentos basal posterior y lateral del lóbulo inferior derecho; y los segmentos lingular inferior, basal anteromedial y basal lateral del lóbulo inferior izquierdo. Pulmones adecuadamente insuflados, sin imágenes nódulos sospechosos. En el segmento lingular inferior se identifica una imagen de condensación heterogénea en forma de cuña, con base pleural diafragmática. Superficies pleurales y pericardio sin alteraciones. Tronco de la arteria pulmonar de 20 mm de diámetro. Cámaras cardiacas de tamaño conservado, con relación VD/VI < 1. Con septo de convexidad izquierda. No se identifica reflujo de medio de contraste hacia vena cava inferior. No se identifican adenopatías mediastínicas, ni hiliares. Árbol traqueo-bronquial principal permeable. Esqueleto torácico sin lesiones.

Impresión:
Tromboembolismo pulmonar de aspecto agudo segmentario bilateral, sin signos de sobrecarga ventricular. Oequeña imagen sugerente de Infarto pulmonar lingular inferior.